Antecedentes clínicos de Ca de pulmón en etapa 4. Control. Se dispone de tomografía computada previa del 2 de junio del 2017 para comparar. Hallazgos. Significativa disminución de volumen de prominente proceso expansivo que ocupa el lóbulo superior derecho e infiltra la pared torácica superior y plano muscular a nivel del ápex. Mide un espesor aproximado de 28 mm en la actualidad siendo previamente de 92mm. Destrucción ósea del primer, segundo y tercer arco costal adyacentes, asociado a importante disminución de volumen, probablemente secundario a radioterapia. Se han agregado numerosos nódulos pulmonares bilaterales vascularizados no visibles en estudio previo, a modo de ejemplo un nódulo de 29 mm segmento apicoposterior del lóbulo superior izquierdo (imagen 45). No se observan derrame pleural derecho loculado. Corazón de tamaño normal. No hay derrame pericárdico. Arteria pulmonar de calibre conservado. Aorta de calibre normal, elongada. Vena cava superior permeable. Diminución de tamaño de múltiples adenopatías en los distintos grupos del mediastino y en ambos hilios pulmonares, así como axilares, supraclaviculares y yugulares medias visibles, identificándose en la actualidad linfonodos con espesores no mayor de 3 mm. No se han agregado nuevas adenopatías. Se han agregado lesiones óseas escapulares izquierdas y en cuerpo vertebral de T11 de carácter destructivo.
Impresión: Disminución de volumen y retracción de la lesión primaria en el lóbulo superior derecho, probablemente posterior a radioterapia, con respecto al control previo disponible. Se han agregado múltiples implantes pulmonares y oseos. Diminución de tamaño de múltiples adenopatías.